Informe de TC de tórax

Hallazgos:
Vía aérea principal permeable. No se observan focos de condensación. Mínimos fenómenos atelectásicos en lóbulo inferior izquierdo, lóbulo medio y língula. Persiste pequeño nódulo de 3 mm en el segmento anterior del LSD (Imagen 59) y nódulo sólido triangular del segmento basal lateral del LII, de 3 mm ya descritos, sin variaciones (Imagen 110). Nódulo adosado a la pleura del segmento basal lateral del LII de 3 mm, con aspecto de linfonodo pulmonar (Imagen 122). Pequeña imagen quística subpleural de 9 mm, en lóbulo inferior derecho, sin cambios significativos, inespecífica. No se observa derrame pleural. Grandes vasos mediastínicos de calibre y trayecto normales. Corazón de tamaño normal. No se observan linfonodos mediastínicos mayores a 10 mm. Esqueleto torácico sin lesiones destructivas.

Impresión:
Examen sin cambios respecto al estudio previo.